TC de tórax
Hallazgos: Hipoinsuflación pulmonar y artefacto de movimiento respiratorio. Vía aérea principal permeable, con algunas secreciones bronquiales. Micronódulos pulmonares bilaterales de distribución perilinfática. También se identifica nódulos y masas pulmonares bilaterales irregulares de hasta 55 mm, que pueden corresponder a confluencia de micronódulos, de distribución perihiliar y mayor compromiso de las regiones medias, asociado a opacidades en vidrio esmerilado adyacentes. No se identifica nódulos cavitados. Engrosamiento septal bilateral. Leve derrame pleural bilateral de predominio izquierdo. Corazón levemente aumentado de tamaño. Ateromatosis coronaria. No se observa derrame pericárdico. Marcapasos en región pectoral izquierda con extremo distal de electrodos en aurícula y ventrículo derechos. Tronco de la arteria pulmonar de 32 mm. Aorta y vasos supraaórticos de calibre normal, con ateromatosis. Adenopatías mediastínicas de hasta 15 mm en la región subcarinal. Fractura antigua del aspecto lateral de la segunda costilla derecha y del cuerpo esternal. Fractura por aplastamiento de los cuerpos vertebrales T7 y L2. Hígado de tamaño y densidad normales, de contorno globuloso. Vesícula con cálculos, asociado a calcificación parietal difusa. Divertículos colónicos no complicados. Adenopatías en el ligamento gastrohepático, hilio hepático y retroperitoneales de hasta 12 mm.
Impresión: Hallazgos compatibles con neumoconiosis complicada (silicosis con fibrosis masiva progresiva). Leve derrame pleural bilateral. Leve dilatación del tronco de la arteria pulmonar. Cardiomegalia leve. Adenopatías mediastínicas, peritoneales y retroperitoneales. Fracturas antiguas costal derecha y esternal. Fractura por aplastamiento de T7 y L2. Vesícula en porcelana asociada a colecistolitiasis. Divertículos colónicos no complicados. Ateromatosis aortocoronaria y de vasos supraaórticos.